TC de tórax
Hallazgos: Examen técnicamente adecuado, con buena opacificación de la arteria pulmonar y sus ramas. No se observan defectos de llene en el árbol arterial pulmonar compatibles con trombos. Tronco de la arteria pulmonar de 26 mm de diámetro. Corazón de tamaño aumentado, con relación VD/VI < 1. Extensas calcificaciones coronarias y en el plano valvular aórtico. Pericardio sin alteraciones. No se observa derrame pleural. Grandes vasos mediastínicos de trayecto conservado. Extensa ateromatosis parcialmente calcificada en el arco aórtico, aorta descendente y ramas supraaórticas. No se observan linfonodos mediastínicos aumentados de tamaño. Linfonodos calcificados cervicales inferiores, axilares derechos. Calcificación subdiafragmática izquierda. Árbol traqueo-bronquial principal permeable. Engrosamiento bronquial difuso. Bronquiectasias en ambos lóbulos superiores, de predominio a derecha y aisladas en el lóbulo medio y segmento basal posterior del lóbulo inferior derecho. Vidrio esmerilado difuso de predominio en lóbulos superiores. No se observan imágenes de condensación ni nódulos pulmonares mayores de 5 mm. Aplastamiento del cuerpo vertebral D12. Se identifican algunos hemangiomas en cuerpos vertebrales. Foco de enostosis en cuerpo vertebral D11. No se identifican lesiones infiltrativas evidentes. Nódulo en región mamaria izquierda de 25 x 26 mm, de contornos lobulados y que realza con el uso de contraste. Lesión nodular hipodensa esplénica con calcificación puntiforme en la periferia de 10 mm, indeterminado. Divertículos de colon sin signos de complicación actual en segmentos visibles.
Impresión: Examen sin evidencias de tromboembolismo pulmonar. Bronquiectasias de predominio en los lóbulos superiores asociado a vidrio esmerilado difuso, hallazgos que pueden estar en contexto de enfermedad de la vía aérea o bien traducir sobreinfección agregada. Ateromatosis aorto -coronaria y de vasos supraaórticos. Nódulo mamario izquierdo, de naturaleza indeterminada.